Informe de TC de tórax
Descripción de hallazgos: Adecuada opacificación de arteria pulmonar y sus ramas. Arteria pulmonar de calibre normal, mide 2 cm. Defecto de llene a nivel de la división de la arteria interlobar izquierda comprometiendo los segmentos basales y a nivel de las arterias segmentarias para el segmento lateral del lóbulo medio y basal lateral derecha. Existe derrame pleural y condensación leve asociados. Relación VD/VI menor a 1. Árbol tráqueo-bronquial principal permeable. No se observa linfonodos mediastínicos aumentados de tamaño. Corazón de tamaño normal.
Impresión: TEP segmentario bilateral.